TC de tórax

Hallazgos:
Examen técnicamente adecuado, con buena opacificación de la arteria pulmonar y sus ramas. No se observan defectos de llene en el árbol arterial pulmonar compatibles con trombos. Tronco de la arteria pulmonar de 28 mm de diámetro. Cámaras cardiacas de tamaño conservado, con relación VD/VI < 1. Grandes vasos mediastínicos de calibre y trayecto conservados. Ateromatosis cálcica aorto-coronaria y de vasos supraaórticos. No se observan linfonodos mediastínicos aumentados de tamaño. Superficies pleurales y pericardio sin alteraciones. Árbol traqueo-bronquial principal permeable. Atelectasias subsegmentarias en el segmento anterior, del lóbulo superior derecho, lóbulo medio, língula y en ambas bases. No se observan imágenes de condensación. Dos nódulo sólidos de 4 mm en el segmento superior del lóbulo inferior derecho (imagen 135 e 147). Esqueleto torácico sin lesiones traumáticas ni infiltrativas evidentes.

Impresión:
Examen sin evidencias de tromboembolismo pulmonar. Ateromatosis aorto-coronaria y de vasos supraaórticos. Atelectasias subsegmentarias bilaterales. Pequeños nódulos sólidos en el lóbulo inferior derecho de aspecto indeterminado.